Tomografía computada de tórax
Descripción de hallazgos: Examen técnicamente adecuado, con buena opacificación de la arteria pulmonar y sus ramas. No se observan defectos de llene en el árbol arterial pulmonar compatibles con trombos. Tronco de la arteria pulmonar dilatado mide 40 mm de diámetro. Cámaras cardiacas de tamaño conservado, con relación VD/VI < 1. Restantes grandes vasos mediastínicos sin alteraciones. No se observan linfonodos mediastínicos aumentados de tamaño. Superficies pleurales y pericardio sin alteraciones. Árbol traqueo-bronquial principal permeable. Múltiples focos de condensación y opacidades en vidrio esmerilado panlobares, con cierto predominio periférico y algo mayores en el aspecto basal y posterior de los lóbulos inferiores. Esqueleto torácico sin lesiones agresivas. Cambios degenerativos en columna lumbar, esternoclaviculares y manubrioesternales. Tubo traqueal bien posicionado, con extremo distal a 33 mm de la carina. Catéter venoso central yugular derecho con extremo distal en la vena cava superior. Sonda enteran con extremo distal en abdomen.
Impresión diagnóstica: Examen sin evidencias de tromboembolismo pulmonar. Hallazgos descritos en paréquima pulmonar son compatibles con neumonía por agente conocido. Dilatación del tronco de la arteria pulmonar.